INFORME DE TC DE TÓRAX
HALLAZGOS: Se obtienen contraste adecuado del tronco de la arteria pulmonar hasta ramas segmentarias. No se observa defectos de llene sugerente de trombo. Tronco de la arteria pulmonar de calibre normal. Cámaras cardíacas de tamaño normal. Focos de condensación con broncograma aéreo en ambos lóbulos inferiores y língula . Bandas atelectásicas subsegmentarias en lóbulos superiores. Derrame pleural laminar la izquierda.
IMPRESIÓN: Sin evidencia de tromboembolía pulmonar. Condensación pulmonar multifocal.